Tomografía computada de tórax

Hallazgos:
Examen técnicamente adecuado, con buena opacificación de la arteria pulmonar y sus ramas. No se observan defectos de llene en el árbol arterial pulmonar compatibles con trombos. Leve aumento de calibre del tronco de arteria pulmonar, mide 32 mm. Corazón de tamaño normal, con relación VD/VI < 1. Adelgazamiento apical del VI, con leve dilatación aneurismática del, asociado a un trombo intracavitario de 17 mm, presente en estudio previo. Ateromatosis calcificada coronaria. Aorta de calibre y trayecto normal, con placas parietales parcialmente calcificadas. Arteria subclavia derecha aberrante como variante anatómica conocida. Adenopatías paratraqueales inferiores bilaterales, hiliares izquierdas y subcarinales de hasta 15 mm. No se observa derrame pleural ni pericárdico. Vía aérea principal permeable. Aumento del número y tamaño de los nódulos pulmonares bilaterales conocidos. El nódulo de mayor tamaño se ubica en el segmento superior del lóbulo inferior derecho, mide aproximadamente 20 mm. No se observa focos de condensación. Esqueleto torácico sin lesiones de aspecto agresivo.

Impresión:
Examen sin evidencias de tromboembolismo pulmonar. Leve dilatación del tronco de la arteria pulmonar. Signos de progresión del compromiso metastásico pulmonar conocido, con aumento de tamaño y número de las adenopatías mediastínicas. Secuelas de infarto al miocardio apical izquierdo, con dilatación aneurismática y trombo intracavitario, sin variaciones significativas.